Informe de TC de tórax

Descripción de hallazgos:
Árbol tráqueo-bronquial principal permeable. No se observa focos de condensación. Nódulos de 3 mm en segmentos lateral del lóbulo medio, basal anteromedial del lóbulo inferior izquierdo y basal lateral del lóbulo inferior derecho (imágenes 116, 105 y 109). Nódulo de 4 mm en el segmento basal lateral del lobulo inferior izquierdo (imagen 135). Superficies pleurales y pericardio sin alteraciones. Corazón de tamaño normal. Grandes vasos mediastínicos de trayecto y calibre habituales. No se observa linfonodos mediastínicos ni hiliares mayores a 10 mm. Esqueleto torácico sin lesiones infiltrativas.

Impresión diagnóstica:
Pequeños nódulos pulmonares bilaterales de naturaleza indeterminada.